Informe de TC de tórax

Hallazgos:
Árbol tráqueo bronquial principal permeable. No se observa foco de condensación ni nódulos pulmonares mayores a 3 mm. Densidades reticulares e irregulares corticales en ambos pulmones, asociadas a escasas bronquiolectasias por tracción como signo de fibrosis. Grandes vasos mediastínicos de trayecto conservado. El tronco de la arteria pulmonar mide 32 mm. Placas calcificadas en aorta descendente. Linfonodos mediastínicos sin aumento de tamaño. Esqueleto torácico sin lesiones líticas. Espondilosis multisegmentaria. No se observa derrame pleural ni pericárdico.

Impresión:
Sin evidencia de diseminación intratorácica. Escasos elementos de fibrosis cortical pulmonar de carácter inespecífico.